Descripción de hallazgos:
Examen limitado en interpretación por artefacto de movimiento. Árbol traqueo-bronquial principal permeable. Pulmones hipoinsuflados. No se observan imágenes de condensación ni nódulos sospechosos mayores a 6 mm. Opacidades reticulares subpleurales de predominio segmentos postero inferiores, mayores a derecha. Tenues bandas atelectásicas subsegmentarias basales izquierdas, que puede ser de origen hipoventilatorio. Superficies pleurales y pericardio sin alteraciones. Corazón de tamaño aumentado, con relación VD/VI >1. Grandes vasos mediastínicos de trayecto normales. Dilatación del tronco arteria pulmonar, mide 34 mm y dilatación aneurismática del arco aórtico distal, mide 40 mm. Placas de ateroma calcificado en arco aórtico y aorta descendente. No se observan linfonodos mediastínicos aumentados de tamaño. Espondilosis multisegmentaria.

Impresión:
Pequeñas bandas atelectásicas subsegmentarias basales izquierdas. Signos de hipertensión pulmonar. Dilatación aneurismática del arco aórtico distal. Ateromatosis de la aorta